TC de tórax

Descripción de hallazgos:
Árbol traqueo bronquial principal permeable. Parénquima pulmonar de estructura conservada, sin focos de condensación. Opacidades reticulares subpleurales bilaterales de lóbulos inferiores, mayor a derecha. Nódulo pulmonar de 3 mm en segmento superior del LID. Nódulo pulmonar de 5 mm en segmento apicoposterior de LSI. Superficies pleurales sin alteraciones. Grandes vasos mediastínicos de calibre normal. Corazón de tamaño normal. Pericardio sin alteraciones. Linfonodo paracardiaco levemente aumentado de tamaño, mide 7 mm. Esqueleto toráxico sin alteraciones.

Impresión:
Dos pequeños nódulos pulmonares de naturaleza indeterminada. Linfonodo paracardiaco levemente aumentado de tamaño.